Informe de TC de tórax

Hallazgos:
Árbol traqueo-bronquial principal permeable. No se observan focos de condensación. Nódulo sólido de 7 mm en lóbulo inferior derecho (imagen 141), sin cambios. Restantes nódulos pericisurales descritos tampoco muestran cambios. No han aparecido nuevos nódulos. Han disminuido en densidad y número los focos de vidrio esmerilado presentes en estudio previo, especialmente en lóbulos superiores, medio y língula y han aparecido otros nuevos de morfología nodular en segmentos superior y basal posterior del LID (imágenes 140 y 158) y apicoposterior del lóbulo superior izquierdo imágenes 98 y 100). Se mantiene sin cambios el discreto aumento del engrosamiento liso de los septos de predomino superior. Enfisema paraseptal sin cambios. No se identifica derrame pleural ni pericárdico. Corazón de tamaño normal. Grandes vasos mediastínicos de calibre conservado. No se aprecian linfonodos mediastínicos, hiliares ni axilares aumentados de tamaño. Tampoco lesiones óseas de aspecto agresivo.

Impresión:
Significativa disminución en extensión y densidad de los focos de vidrio esmerilado bilaterales visibles previamente, y aparición de otros pequeños nuevos nodulares en lóbulo superior izquierdo e inferior derecho. Resto sin cambios significativos que consignar.